Informe de TC de tórax

Descripción de hallazgos:
Vía aérea principal permeable, de paredes engrosadas en forma difusa. Opacidades reticulares y bronquiolectasias por tracción pulmonares de extensión muy limitada, de la periferia de lóbulos inferiores. No se observa panal. Engrosamiento septal liso, sin cambios. Extensas opacidades parcheadas en vidrio esmerilado, que respecto al estudio previo han aumentado, especialmente en lóbulo medio, língula y lóbulos inferiores, algunos focos de lóbulos superiores se han resuelto. Pequeños focos de consolidación peribronquiales. No se observan nódulos sospechosos mayores de 5 mm. Derrame pleural laminar bilateral, de similar cuantía respecto al previo. Dilatación del tronco arteria pulmonar hasta 38 mm. Calcificaciones parietales aórticas y en troncos supraaórticos. Corazón aumentado de tamaño. Calcificación severa de la válvula aórtica. Dos adenopatías paratraqueales izquierdas han aumentado levemente de tamaño, midiendo actualmente 12 mm respecto a 10 mm del previo, resto estable. Espondilosis dorsal. No se observa lesiones óseas destructivas.

Impresión diagnóstica:
Extensa opacidad en vidrio esmerilado, que en general han aumentado con respecto estudio previo, en el contexto plantean como principales diagnósticos diferenciales congestión pulmonar o proceso inflamatorio - Infeccioso. Alteración pulmonar intersticial de limitada extensión, sin panalización. Esclerosis cálcica avanzada de la válvula aórtica, cardiomegalia. Signos de hipertensión pulmonar.